Tomografía computada de tórax

Hallazgos:
Árbol traqueo-bronquial principal permeable. Pulmones adecuadamente insuflados, sin imágenes de vidrio esmerilado ni focos de condensación. No se observa nódulos pulmonares sospechosos mayores de 5 mm. Superficies pleurales y pericardio sin alteraciones. Corazón de tamaño normal. Tronco de la arteria pulmonar de 25 mm. Relación VD/VI <1. Grandes vasos mediastínicos de trayecto y calibre normales. Ateromatosis cálcica aórtica y de vasos supraaórticos. Tiroides de tamaño y atenuación normal. No se observan linfonodos mediastínicos ni axilares aumentados de tamaño. Esqueleto torácico sin lesiones infiltrativas ni traumáticas. Leves cambios degenerativos en columna dorsal superior.

Impresión:
Ateromatosis aórtica y de vasos supraaórticos.